TC de tórax
Descripción de hallazgos: Arbol traqueo bronquial principal permeable. Calcificaciones parietales en el arco aórtico. No se observa linfonodos mediastínicos aumentados de tamaño. Discreta dilatación de la raíz aórtica, alcanzando un diámetro de aorta ascendente que alcanza un diámetro de 4,3 cm a nivel de los senos de Valsalva. No se observa derrame pleural. Cámaras cardiacas de tamaño normal.
Impresión: Enfisema pulmonar. Discreta dilatación de la raíz aórtica. Ateromatosis cálcica aórtica.